Hallazgos: Árbol tráqueo-bronquial principal permeable. Grandes vasos mediastínicos de trayecto y calibre normal. Pulmones bien insuflados, sin sombras de condensación ni nódulos. Fenómenos hipoventilatorios basales. No se observa derrame pleural. No se observa linfonodos mediastínicos aumentados de tamaño. Corazón de tamaño normal. En ventana ósea se identifican fracturas de rasgo transverso en la base de las apofisis transversas desde L1 a L4, no se identifican fracturas costales.
Impresión: Fracturas en la base de las apofisis transversas desde L1 a L4.